TOMOGRAFÍA COMPUTADA DE TÓRAX
HALLAZGOS: Se evalúa nódulo en el segmento anterior del lóbulo inferior derecho y nódulos en lóbulo superior izquierdo, los cuales no han aumentado de tamaño en relación a control previo. No se evidencian nuevas imágenes nodulares en este estudio. No se observan focos de condensación pulmonar ni derrame pleural. Grandes vasos mediastínicos y sus ramas de trayecto normal y calibre conservado. Ateromas calcificados a nivel de la aorta. Cámaras cardíacas de amplitud conservada. No se observan linfonodos mediastínicos ni hiliares aumentados de tamaño.
IMPRESIÓN: Nódulos pulmonares sin cambios significativos en relación a control previo. Ateromatosis aórtica.